Informe de TC de tórax
Hallazgos: Arbol tráqueo bronquial principal permeable. Se mantienen sin cambios los nódulos pulmonares calcificados. No se observa derrame pleural ni neumotórax. Corazón de tamaño normal. No se observa derrame pericárdico. No se observa linfonodos mediastínicos aumentados de tamaño. Grandes vasos mediastínicos de calibre conservado, permeables.
Impresión: Examen sin evidencias de diseminación intratorácica.